TC DE TÓRAX
HALLAZGOS: Árbol traqueo-bronquial principal permeable. Cambios cicatriciales postquirúrgicos en el lóbulo superior derecho. No se observa imágenes de condensación. Pequeños nódulos pulmonares derechos sin cambios respecto a estudio previo. Superficies pleurales y pericardio sin alteraciones. Corazón de tamaño normal. Grandes vasos mediastínicos de calibre y trayecto conservados. Calcificaciones en la válvula aórtica. Ateromatosis calcificada aórtica y supraaórtica. No se identifica linfonodos mediastínicos aumentado de tamaño. No se observa lesiones óseas infiltrativas ni destructivas. Pequeña hernia de Bochdalek izquierda con contenido adiposo, sin signos complicación.
IMPRESIÓN DIAGNÓSTICA: Pequeños nódulos pulmonares derechos sin cambios significativos. Ateromatosis aórtica y supraaórtica.